Tomografía computada de tórax
Descripción de hallazgos: Árbol traqueo-bronquial principal permeable. Opacidad en vidrio del lado basales posteriores principalmente en lóbulos inferiores y en menor medida en los lóbulos superiores, asociados a leve hemotórax derecho. No hay signos de neumotórax. Corazón de tamaño normal. No se observa engrosamiento ni derrame pericárdico. Grandes vasos mediastínicos de trayecto y calibre conservados. No se identifican adenopatías hiliares ni mediastínicas. Fractura de los arcos posteriores de las costillas derechas 10°, 11° y 12°. Fracturas en el ángulo posterior de las costillas derechas 7°, 8° y 9°. Fractura de las apófisis transversas derechas de T10,, L1 y L2. Impresión: O
Impresión diagnóstica: Hemotórax laminar derecho. Fracturas de las costilla derechas desde la 7° a la 12°. Fractura de las apófisis transversas derechas T10, L1 y L2.